Hallazgos:
Vía aérea principal permeable. No se observa focos de condensación, tampoco nódulos pulmonares mayores de 5 mm. Leve enfisema pulmonar centroacinar. No se observa derrame pleural. Grandes vasos mediastínicos permeables y de calibre conservado. Corazón de tamaño normal. No se observa derrame pericárdico. Linfonodos hiliares y mediastínicos normales. Esqueleto torácico sin lesiones de aspecto agresivo.

Impresión:
Sin evidencias de diseminación secundaria. Enfisema pulmonar.